TC DE TÓRAX

DESCRIPCIÓN DE HALLAZGOS:
Vía aérea principal permeable y de calibre normal. No se observa focos de condensación. Dos nódulos pulmonares de 4 mm en los segmentos apical del lóbulo superior derecho (91) y basal posterior del lóbulo inferior derecho (210). Otros nodulillos de 3 mm en el pulmón derecho. No se observa derrame pleural. Grandes vasos mediastínicos de calibre normal. Corazón con aparente aumento de tamaño del VD. No se observa derrame pericárdico. Imagen densa alargada en relación al pericardio basal del VD de 11 mm. No se observaron adenopatías. DAI en pared abdominal anterosuperior izquierda, con extremos de electrodos en aurícula derecha y en el plano muscular de la pared dorsal superior. Sin lesiones óseas de carácter agresivo.

IMPRESIÓN:
Pequeños nódulos pulmonares derechos de naturaleza indeterminada.